Descripción de hallazgos: Aorta torácica de calibre normal en todos sus segmentos. No se aprecian calcificaciones parietales en segmento torácico ascendente. Leve calcificación del arco aórtico. Troncos vasculares supraaórticos de configuración habitual y de calibre conservado. Tronco de la arteria pulmonar de calibre normal. Corazón de tamaño normal. Calcificaciones en vasos coronarios. Leve derrame pericárdico. No identifico adherencias fijas a la pared anterior del tórax. Superficies pleurales sin alteraciones. Vía aérea central principal permeable. No se observan focos de condensación ni nódulos sospechosos. No observo adenopatías en mediastino. Esqueleto torácico sin lesiones agresivas evidentes. Pequeño cálculo calcificado en la vesícula biliar.
Impresión diagnóstica: Leve ateromatosis cálcica aórtica, sin identificar placas en aorta ascendente. Calcificaciones en vasos coronarios. Leve derrame pericárdico. Colecistolitiasis.